Descripción de hallazgos:
Árbol tráqueo bronquial principal permeable. Enfisema paraseptal de mínima cantidad. Pulmones adecuadamente insuflados sin imágenes de condensación ni nódulos mayores de 4 mm. Imágenes de reticulado en ambos lóbulos inferiores sin claro gradiente, con bronquiolectasias aisaladas .No se observa panal. Corazón de tamaño normal. Ateromatosis de arterias coronarias. Superficies pleurales y pericárdicas sin alteraciones. Grandes vasos mediastínicos de trayecto y calibre normal. No se observan linfonodos mediastínicos aumentados de tamaño. Linfonodos paratraqueales de hasta 8 mm. Esqueleto torácico sin lesiones traumáticas ni infiltrativas evidentes. Espondilosis dorsal Lóbulo tiroideo izquierdo se observa imagen hipodensa sugerente de quiste de 3 mm.

Impresión:
Examen sin evidencia de diseminación intra torácica Elementos de fibrosis en lóbulos inferiores, que puede ser secundario a toxicidad a drogas Escaso enfisema pulmonar. Ateromatosis coronarias.